TC DE TÓRAX

HALLAZGOS:
Vía aérea principal permeable. Escaso enfisema paraseptal en lóbulos superior derecho. Material de sutura en la región apical del pulmón derecho. No se observa focos de condensación ni nódulos pulmonares mayores de 4 mm. No se observa derrame pleural. Grandes vasos del mediastino permeables y de calibre conservado. Corazón de tamaño normal. Linfonodos mediastínicos de tamaño normal. No se observan adenopatías axilares. Esqueleto torácico sin lesiones destructivas.

IMPRESIÓN:
Sin evidencia de diseminación de enfermedad de base.